Descripción de hallazgos: Árbol tráqueo-bronquial principal permeable. Grandes vasos mediastínicos de trayecto y calibre normal. Pulmones bien insuflados. Han desaparecido las condensaciones descritas en examen previo. Persiste imagen densa parcialmente calcificada de 25 mm asociada a atelectasia subsegmentaria cicatricial, que se observaba en examen previo en segmento superior del lóbulo inferior derecho. Nódulo completamente calcificado de tamaño similar a examen previo en segmento lateral del lóbulo medio. Se delimitan tres nódulos más, también calcificados, el mayor de 10 mm y en segmento superior del lóbulo inferior derecho, benignos. Han regresado los derrames pleurales descritos en examen previo. Adenopatía mediastínica paratraqueal derecha e hiliar derecho, observados en examen anterior, han disminuido de tamaño, volviendo a la normalidad. Corazón de tamaño normal.
Impresión: Resolución de las condensaciones, derrame y adenopatías descritas en examen previo. Nódulos pulmonares calcificados de aspecto benigno. Atelectasia subsegmentaria de segmento superior del lóbulo inferior derecho de aspecto cicatricial.